Hallazgos: Árbol traqueo-bronquial principal permeable, con leve engrosamiento de las paredes bronquiales. Pequeñas impactaciones mucosas de la vía aérea distal. Leve enfisema centrolobulillar y paraseptal, sin variaciones significativas. Atelectasia cicatricial parcial del lóbulo medio, asociado a bronquiectasias, sin cambios. No se aprecia focos de condensación ni nódulos mayores de 5 mm. Superficies pleurales y pericardio sin alteraciones. Corazón de tamaño normal. Calcificación valvular aórtica y de arterias coronarias. Menor calibre de la vena yugular interna izquierda, que pudiera corresponder a trombosis crónica. Restantes vasos mediastínicos de trayecto y calibre normales, permeables. Leve ateromatosis cálcica en el arco aórtico. No se observa linfonodos mediastínicos aumentados de tamaño. Reservorio de quimioterapia en la pared torácica superior izquierda, con catéter con extremo distal en vena innominada. Fractura por aplastamiento del cuerpo vertebral de L1, sin cambios.
Impresión diagnóstica: Examen sin hallazgos sugerentes de diseminación en el tórax. Leve enfisema pulmonar. Atelectasia parcial del lóbulo medio cicatricial, sin cambios significativos. Resto del estudio sin variaciones.